Informe de TC de tórax
Descripción de hallazgos: Examen técnicamente adecuado, con buena opacificación de la arteria pulmonar y sus ramas. No se observan defectos de llene en el árbol arterial pulmonar compatibles con trombos. Tronco de la arteria pulmonar de 22 mm de diámetro. Corazón de tamaño conservado, con relación VD/VI < 1. Pericardio sin alteraciones. Grandes vasos mediastínicos sin alteraciones. Calcificación del ligamento arterioso. Como variante la arteria carótida común izquierda emerge del tronco braquiocefálico. No se observan linfonodos mediastínicos aumentados de tamaño. No se observa derrame pleural ni neumotórax. Tráquea y bronquios principales permeables. Artefacto de movimiento que limitada la evaluación del parénquima pulmonar, bajo estas condiciones no se observa imagen de condensación ni nódulos mayores de 5 mm. Atelectasias subsegmentarias bilaterales de predominio basal. No se observan lesiones traumáticas ni de aspecto agresivo evidentes. Múltiples nódulos y calcificaciones redondeadas en región axilar y dorsal izquierda.
Impresión: Examen sin evidencia de tromboembolismo pulmonar. Múltiples nódulos y calcificaciones redondeadas en región axilar y dorsal izquierda, indeterminadas.